Hallazgos: Examen técnicamente adecuado, con buena opacificación de la arteria pulmonar y sus ramas. No se observan defectos de llene en el árbol arterial pulmonar compatibles con trombos. Tronco de la arteria pulmonar de 27 mm de diámetro. Cámaras cardiacas de tamaño conservado, con relación VD/VI < 1. Grandes vasos mediastínicos de trayecto calibre conservados. No se observa derrame pericárdico. Ateromatosis cálcica del cayado aórtico, vasos supraaórticos, y arterias coronarias. No se observan linfonodos mediastínicos aumentados de tamaño. No se observa derrame pleural ni neumotórax. Árbol traqueo-bronquial principal permeable. Atelectasia subsegmentaria lingular inferior izquierda. no se observan imágenes de condensación ni nódulos pulmonares. Nódulo en relación a glándula mamaria derecha, con algunas calcificaciones en su interior, mide hasta 12 mm. Espondilosis dorsal multisegmentaria. Tornillo de osteosíntesis en relación a la cabeza humeral derecha.
Impresión diagnóstica: Examen sin evidencias de tromboembolismo pulmonar. Ateromatosis cálcica aórtica y de las arterias coronarias. Nódulo mamario derecho, de naturaleza indeterminada.